INFORME DE TC DE TÓRAX
DESCRIPCIÓN DE HALLAZGOS: Traquea y bronquios principales permeables. Foco de condensación en el segmento posterior del lóbulo superior derecho asociado a pequeñas opacidades de relleno alveolar en el parénquima pulmonar adyacente. En el segmento lingular y segmento anterior del lobulo superior izquierdo se observa densidades centrolobulillares, algunas con configuración en árbol en brote. Opacidades lineales compatibles con atelectasias en base pulmonar derecha. Corazón aumentado de tamaño. Leve derrame pericárdico. Aorta de calibre conservado, al igual que sus ramas se observa permeable con algunas placas de ateroma calcificadas en su pared. Linfonodos mediastínicos sin cambios. Linfonodo cervical en el espacio VII de hasta 13 mm. de diámetro. Adenopatias axilares bilaterales. No se observa derrame pleural.
IMPRESIÓN: Foco de condensación en el segmento posterior del lóbulo superior derecho. Adenopatía cervical baja y axilares bilaterales. Ateromatosis cálcica de la aorta.